Tomografía computada de tórax

Hallazgos:
Todos los vasos del territorio arterial pulmonar sin defectos endoluminales sugerentes de tromboembolismo. Tráquea y bronquios fuentes permeables. Proceso expansivo hipodenso central el lóbulo inferior izquierdo que oblitera bronquios segmentarios y subsegmentarios, parcialmente definido, mide aproximadamente 41 mm, previamente de 35 mm, determina atelectasia distal. Otro nódulo en el segmento basal anteromedial del mismo lóbulo, hipodenso de 31 mm, previamente de 23 mm. Atelectasia de gran parte del lóbulo superior izquierdo, no presente en examen previo. Enfisema pulmonar sin cambios. Progresión del derrame pleural izquierdo, actualmente extenso, asociado a engrosamiento y realce de la pleura, loculado hacia anterior y con contenido hiperdenso posiblemente por material de pleurodesis en la región basal. No se han agregado aéreas de condensación. Pequeños nódulos en el pulmón izquierdo de hasta 8 mm, mayores que en estudio previo. Corazón de tamaño normal, desplazado hacia la derecha. Aorta de calibre normal. Linfonodos mediastínicos menores de 10 mm, sin embargo, todos son de mayor tamaño que en examen previo. Linfonodos hiliares bilaterales de hasta 13 mm en el hilio derecho. Se ha instalado catéter reservorio quimioterapia con extremo distal en vena cava superior. No se han agregado lesiones óseas destructivas. Engrosamiento de la glándula suprarrenal izquierda. Signos de daño hepático crónico con desarrollo de circulación colateral portosistémica.

Impresión:
Examen sin evidencias de tromboembolismo pulmonar. Incremento de tamaño de lesiones nodulares en el lóbulo inferior izquierdo y de los pequeños nódulos pulmonares izquierdos. Derrame pleural extenso loculado izquierdo, con caracteres de exudado, posiblemente neoplásico. Atelectasia del lóbulo superior izquierdo y mayor compromiso atelectásico del lóbulo inferior izquierdo. Adenopatías hiliares, de mayor tamaño. Signos de daño hepático crónico asociado a hipertensión portal.